TC de tórax
Descripción de hallazgos: Adecuado contraste de la arteria pulmonar y sus ramas, no se identificaron defectos de llenado que sugieran trombos. Tronco de la arteria pulmonar de calibre normal. Corazón de tamaño normal, no se observa derrame pericárdico. Aorta torácica permeable y de calibre normal. Linfonodos hiliares derechos y subcarinales de hasta 12 mm. No se observa derrame pleural ni neumotórax. Vía aérea principal permeable. Compromiso pulmonar multifocal caracterizado por vidrio esmerilado peribroncovascular y periférico y bandas parenquimatosas, que comprometen todos los lóbulos, algo mayor de las regiones medias y superiores, se asocian a pequeños focos de condensación periféricos en lóbulo superior derecho y lóbulos inferiores. Sin lesiones óseas de carácter agresivo.
Impresión: Sin evidencia de tromboembolismo pulmonar. Neumonía multifocal con patrón altamente sugerente de Covid 19. Pequeñas adenopatías subcarinales e hiliares derechas.